TOMOGRAFÍA COMPUTADA DE TÓRAX

HALLAZGOS:
Adecuado contraste de la arteria pulmonar y sus ramas. No se observa defectos de llene sugerentes de trombos. Tronco de la arteria pulmonar de calibre normal. Corazón de tamaño conservado. Calcificaciones en el plano valvular aórtico. Aorta torácica de calibre conservado, con calcificaciones parietales. No se observa adenopatías ni derrame pleural. Muy pequeña hernia hiatal por deslizamiento. Vía aérea principal permeable, con engrosamiento difuso de las paredes bronquiales. No se observa focos de condensación ni nódulos pulmonares sospechosos. Quistes pulmonares aislados bilaterales, posiblemente enfisematosos. Esqueleto torácico sin lesiones traumáticas o infiltrativas.

IMPRESIÓN:
Sin evidencias de tromboembolismo pulmonar. Ateromatosis aórtica.